Tomografía computada de tórax

Hallazgos:
Árbol traqueo-bronquial principal permeable. Engrosamiento de las paredes bronquiales. No se observa focos de condensación. Nódulos en vidrio esmerilado de 5 mm en segmento posterior del lóbulo superior derecho y anterior del lóbulo superior izquierdo (imagen 55 y 107). Nódulos de 3 mm en segmento anterior de lóbulo superior derecho (imagen 66) y en el lóbulo medio (imagen 166 y 173). Nódulo de 2 mm en segmento posterior de lóbulo superior derecho (imagen 53). Nódulos de 3 mm en segmento basal posterior y lateral del lóbulo inferior izquierdo (imagen 195 y 222 respectivamente). Los nódulos descritos no muestran variaciones significativas. Tenues opacidades en vidrio esmerilado mal delimitadas en segmentos basales de ambos lóbulos inferiores, sin variaciones. Superficies pleurales y pericardio sin alteraciones. Corazón de tamaño normal. Ateromatosis calcificada de la aorta descendente. No se observa de dos nódulos mediastínicos aumentado de tamaño. Esqueleto torácico sin lesiones traumáticas ni destructivas. Nódulo suprarrenal derecho, hipodenso, de 14 x 15 mm. que no ha variado

Impresión diagnóstica:
Nódulos pulmonares bilaterales, que permanecen estables. tenue opacidad en vidrio esmerilado de predominio basal bilateral, posiblemente de naturaleza inflamatoria. Ateromatosis cálcica aórtica. Nódulo suprarrenal derecho, estable.